TC de tórax

Hallazgos:
Examen con artefacto de movimiento. Cánula de traqueostomía bien posicionada, con extremo distal a 36 mm de la carina. Árbol tráqueo-bronquial principal permeable. Distorsión de la arquitectura pulmonar, sin panalización, ya descrito previamente. bandas atelectasicas bibasales y adyacente a la cisura horizontal derecha Han aparecido múltiples opacidades en vidrio esmerilado, de bordes mal definidos, de distribución parcheada, asociado a focos de relleno alveolar bibasales. No se observan hallazgos sospechosos de edema pulmonar. Leve derrame pleural bilateral, no presente en estudio anterior. Corazón de tamaño normal, pericardio fino. Ateromatosis cálcica de los vasos supraaórticos. aorta torácica, ramas principales y arterias coronarias. Grandes vasos mediastínicos de trayecto y calibre normales, sin cambios. Linfonodos mediastínicos, sin cambios. Nódulo paratraqueal inferior derecho y subcarinal calcificados. Vías venosa yugular derecha (2) con extremo distal en vena cava superior y otro en la vena innominada Sonda enteral por esófago torácico (2) con extremos dirigidos hacia el abdomen. Resto sin cambios significativos.

Impresión:
Aumento atenuación en vidrio esmerilado bilateral y focos de condensación bibasales, no específicos. Puede estar en contexto de un compromiso inflamatorio-infeccioso o distress respiratorio. Leve derrame pleural bilateral Resto del estudio sin variaciones.